Informe de TC de tórax
Hallazgos: Estudio limitado por artefacto de movimiento respiratorio. Vía aérea central principal permeable, con disminución progresiva del calibre de los bronquios segmentarios del pulmón izquierdo. Marcado engrosamiento pleural izquierdo irregular, concéntrico y nodular, de mayor espesor en región apical, en relación a la cisura y hacia el aspecto basal posterior donde alcanza un grosor de 5 cm. Se asocia la presencia de múltiples nódulos pulmonares bilaterales de distribución al azar y engrosamiento irregular de los septos. Disminución del volumen pulmonar izquierdo. Leve derrame pleural derecho y laminar izquierdo. Moderado a severo derrame pericárdico, con un espesor anterior de hasta 25 mm. Corazón de tamaño conservado. Aorta torácica de calibre normal en todos sus segmentos, con algunas placas ateromatosas en el arco y aorta descendente. Troncos vasculares supraaórticos con pequeñas placas ateromatosas y elongados. Tronco de la arteria pulmonar de calibre conservado. Estenosis progresiva de las ramas subsegmentarias izquierdas de la arteria pulmonar, al igual que del árbol bronquial, posiblemente por infiltración. Algunas adenopatías mediastínicas y tejido de partes blandas de aspecto neoplásico en relación al hilio pulmonar izquierdo. Esqueleto torácico con múltiples lesiones escleróticas en cuerpos vertebrales, esternón, escápulas y arcos costales. Reservorio de quimioterapia región pectoral izquierda, con extremo distal del catéter en aurícula derecha.
Impresión: Moderado a severo derrame pericárdico Engrosamiento pleural izquierdo de aspecto, adenopatías y tejido de partes blandas en relación el hilio pulmonar izquierdo, de aspecto neoplásico. Múltiples nódulos pulmonares bilaterales y lesiones escleróticas en esqueleto torácicometastásicas. Engrosamiento irregular septal con el aspecto de linfangitis carcinomatosa. Leve derrame pleural bilateral, mayor a derecha.